TC de tórax

Hallazgos:
Árbol traqueo-bronquial principal permeable. Pulmones adecuadamente insuflados. Foco de condensación que afecta a los segmentos superior, basal lateral y anterior del LID. No se identifican signos de cavitación. Nódulos sólidos de 4 mm en los segmentos posterior del LSD (img 60), anterior del LSI (Img 62) y basal lateral del LII (Img 100), este último con un tenue halo de vidrio esmerilado. Nódulo sólido de 3 mm en el segmento superior de LII (Img 66) Superficies pleurales y pericardio sin alteraciones. Corazón de tamaño normal. Grandes vasos mediastínicos de trayecto y calibre normales. Ateromatosis cálcica de aorta y troncos supra-aórticos. No se observan linfonodos mediastínicos aumentados de tamaño. Esqueleto torácico sin lesiones traumáticas ni infiltrativas evidentes. Disminución difusa de la densidad hepática. Nefrolitiasis derecha no obstructiva.

Impresión diagnóstica:
Foco de condensación neumónico pulmonar derecho. Nódulos pulmonares bilaterales de naturaleza indeterminada. Ateromatosis cálcica aorto-iliaca. Esteatosis hepática.